Tomografía computada de tórax

Descripción de hallazgos:
Árbol tráqueo-bronquial principal permeable. Pulmones bien insuflados, sin imágenes de condensación. Tenues imágenes nodulares, mal definidas con atenuación en vidrio esmerilado, bilaterales, de predominio en lóbulo medio. Nódulo de 8 mm en segmento basal posterior de LII, Nódulo paracisural de 6 mm en el segmento superior del LID, sin cambios. Nódulo subpleural de 4 mm en segmento lateral de LM, sin cambios. No se observa derrame pleural. Grandes vasos mediastínicos de trayecto y calibre normal. No se observa linfonodos mediastínicos aumentados de tamaño. Corazón de tamaño normal. Catéter de quimioterapia con extremo distal en vena cava superior.

Impresión:
Nódulos pulmonares de naturaleza indetermina. El nódulo del LII no era visible en examen previo. Imágenes nodulares con atenuación en vidrio esmerilado que pueden ser de origen inflamatorio.